Tomografía computada de tórax

Hallazgos:
Examen limitado por artefacto de movimiento y estudio en espiración. Vía aérea principal permeable. Leve ascenso del hemidiafragma derecho. Fenómenos atelectásicos en los lóbulos inferiores. Imagen quística de 9 mm en el segmento superior del lóbulo inferior derecho. No se observa derrame pleural ni neumotórax. Aorta torácica permeable y de calibre conservado. El tronco de la arteria pulmonar mide 31 mm. Corazón globalmente aumentado de tamaño. No se observa linfonodos mediastínicos ni hiliares aumentados de tamaño.

Impresión:
Atelectasias parciales de los lóbulos inferiores. Cardiomegalia. Leve aumento de calibre del tronco de la arteria pulmonar.